Informe de TC de tórax
Hallazgos: Árbol traqueo-bronquial principal permeable. Areas de atenuación en vidrio esmerilado, mal delimitadas, de aspecto inflamatorio en ambos lóbulos inferiores. Mínimo enfisema paraseptal en los segmentos apicales de los lóbulos superiores. Atelectasias subsegmentarias en ambos lóbulos inferiores. Superficies pleurales y pericardio sin alteraciones. Corazón de tamaño normal. Linfonodo paracardiaco derecho de 7 mm. Ganglio subaórtico de 10 mm, adenopatías en hilio pulmonar derecho de hasta 10 mm. En el aspecto lateral derecho del mediastino posterior, altura de T4 hay un engrosamiento con densidad partes blandas, mal delimitado, que se insinúa al neuroforamen derecho de T4, mide aproximadamente 12 x 40 mm, y podría corresponder a implante neoplásico. No se demostró alteración de las superficies óseas adyacentes. Grandes vasos mediastínicos de trayecto y calibre normales. Catater venoso central yugular derecho con extremo distal ubicado en vena cava superior.
Impresión diagnóstica: Engrosamiento infiltrativo de mediastino posterior, con respecto de implante neoplásico. Adenopatías mediastínicas y en hilio derecho.